TOMOGRAFÍA COMPUTADA DE TÓRAX
HALLAZGOS: Adquisición en espiración y con artefacto de movimiento respiratorio. Examen con buena opacificación de la arteria pulmonar y sus ramas. No se observa defectos de llene en el árbol arterial pulmonar compatibles con trombos. Tronco de la arteria pulmonar de 27 mm de diámetro, de calibre normal, sin embargo, las ramas lobares muestran amputación brusca hacia la periferia. Cámaras cardiacas de tamaño conservado, con relación VD/VI < 1. Calcificaciones en válvula aórtica y mitral. Pericardio sin alteraciones. Ateromatosis aórtica. Similar tamaño de la adenopatía paratraqueal inferior derecha, mide 15 mm. Derrame pleural leve a derecha y moderado a izquierda, con densidad de agua y sin signos de organización. Persiste la atelectasia lobar inferior y parcial del lóbulo superior izquierdos. Lesiones escleróticas en clavícula y arco costal derechos, así como en cuerpos vertebrales dorsales, sin cambios significativos. Similar tamaño de la masa densidad partes blandas retrocrural izquierda. Edema del tejido celular subcutáneo y mesentérico.
IMPRESIÓN DIAGNÓSTICA: Examen sin evidencias de tromboembolismo pulmonar.